Tomografía computada de tórax

Hallazgos:
Árbol traqueobronquial principal permeable. Bandas atelectásicas bibasales. Parénquima pulmonar sin imágenes de condensación ni nódulos mayores a 5 mm. Superficies pleurales y pericardio sin alteraciones. Corazón de tamaño normal. Aumento diámetro arteria pulmonar, mide hasta 44 mm. Resto de grandes vasos mediastínicos de trayecto y calibre normales. Como variante anatómica se aprecia origen común de la carótida común izquierda y el tronco braquiocefálico. No se observa linfonodos mediastínicos aumentados de tamaño. No se aprecia lesiones óseas traumáticas ni destructivas. Cambios degenerativos de la columna dorsolumbar.

Impresión diagnóstica:
Aumento diámetro arteria pulmonar, puede estar en context de hypertension pulmonar.